Descripción de hallazgos: Examen técnicamente adecuado, con buena opacificación de la arteria pulmonar y sus ramas. No se observan defectos de llene en el árbol arterial pulmonar compatibles con trombos. Tronco de la arteria pulmonar de 30 mm de diámetro. Cámaras cardiacas de tamaño levemente aumentados, en particular aurícula izquierda, con relación VD/VI < 1. Grandes vasos mediastínicos de calibre y trayecto habitual. Placas calcificadas en aorta, vasos supraaórticas y arterias coronarias. Adenopatia subcarinal de 11mm. Leve derrame pericárdico. Árbol traqueo-bronquial principal permeable. Derrame pleural bilateral moderado, mayor a izquierda. con componente intracisural en la cisura mayor izquierda y en la menor a derecha. asociado a atelectasias segmentarias en el LID, língula y LM y subsegmentarias en el LID Engrosamiento septal liso bilateral y difuso, asociado a aéreas de vidrio esmerilado y tenues opacidades centrolobulillares. No se observa nódulos pulmonares mayores a 4 mm. En las vertebras T2, T11 y L1 se observa esclerosis en gran parte de sus cuerpos, presentado T2 fractura del cuerpo vertebral lineal no desplazada . Fracturas costales antiguas bilaterales. Nódulo tiroideo derecho de 6 mm, parcialmente calcificado.
Impresión diagnóstica: Examen sin evidencias de tromboembolismo pulmonar. Derrame pleural bilateral moderado, con componente intracisural mayor a izquierda, asociado a signos de edema pulmonar y cardiomegalia. Leve dilatación del tronco de la arteria pulmonar. Ateromatosis cálcica aorto-coronaria y de vasos supraaorticos. Fractura no desplazada del cuerpo de T2, de temporalidad inderminada. Fracturas costales antiguas bilaterales. Esclerosis del cuerpo vertebral de T2, T11 y L1, de aspecto indeterminado. Nódulo tiroideo. Controlar.